TC DE TÓRAX

HALLAZGOS:
Tráquea y bronquios permeables. Ocupación de bronquios en ambos lóbulos inferiores, posiblemente por secreciones. Moderado engrosamiento bronquial en los lóbulos inferiores y lóbulo medio. Atelectasia y condensación de gran parte de los lóbulos inferiores. Extensa condensación en el lóbulo medio con algunos nódulos adyacentes de distribución peribronquial. Menor compromiso peribronquial en el lóbulo superior derecho. Quiste del espacio aéreo de aspecto enfisematoso, algunas con pequeñas arterias interlobulillares en su interior. Leve derrame pleural bilateral. Grandes vasos del mediastino de trayecto y calibre conservado. Vía venosa con extremo en vena cava superior. Corazón de tamaño normal. Leve cantidad de líquido pericárdico. Linfonodos mediastínicos levemente aumentados de tamaño.

IMPRESIÓN DIAGNÓSTICA:
Hallazgos compatibles con neumonía multifocal . Atelectasia parcial de lóbulos inferiores. Quistes en espacio aéreo de aspecto enfisematoso. Leve derrame pleural y pericárdico.